Hallazgos: Árbol traqueo-bronquial principal permeable. No se observa imágenes de condensación ni nódulos pulmonares sospechosos. Superficies pleurales y pericardio sin alteraciones. Corazón de tamaño normal. Grandes vasos mediastínicos de trayecto y calibre normales. No se observa linfonodos mediastínicos aumentados de tamaño. Pequeño linfonodo calcificado axilar izquierdo. Focos de enostosis en cuerpo vertebral de T9 y cabezas humerales, sin cambios. No se observa otras lesiones óseas.
Impresión diagnóstica: Sin hallazgos patológicos.